Informe de TC de tórax
Hallazgos: Árbol tráqueo-bronquial principal permeable. Pulmones bien insuflados, sin identificarse focos de condensación evidentes. No se observa derrame pleural ni neumotórax. Nódulos pulmonares pequeños, de 3 mm, ubicados en el segmento anterior del lóbulo superior izquierdo y basal ántero-medial del lóbulo inferior izquierdo, sin cambios con respecto a examen previo. Nódulo en cisura mayor derecha, de 3 mm. Grandes vasos mediastínicos de configuración habitual. No se identifica linfonodos aumentados de tamaño mediastínicos. Aorta torácica sin alteraciones.
Impresión: Pequeños nódulos pulmonares izquierdos, sin cambios significativos con respecto a examen previo. Nódulo pulmonar derecho, de naturaleza indeterminada.